Informe de TC de tórax

Descripción de hallazgos:
Tubo traqueal bien situado. Ha disminuido el contenido de densidad de partes blandas en bronquios segmentarios. Persiste foco de atelectasia-condensación del lóbulo inferior izquierdo, de leve mayor magnitud que en estudio previo. Foco de condensación- atelectasia del lóbulo inferior derecho, no presente en estudio previo. Se observa otro foco de condensación con disminución de volumen en el lóbulo superior derecho. Atelectasias subsegmentarias del lóbulo medio y língula. Leve a moderado derrame pleural bilateral, mayor que en el estudio anterior. Cardiomegalia sin variaciones. Sin derrame pericárdico. Tronco de la arteria pulmonar mide 33 mm de calibre. Ateromatosis de aorta y arterias coronarias coronaria. No se observan linfonodos mediastínico mayores de 10 mm. Sonda enteral avanzada hacia estómago. Esqueleto torácico sin lesiones infiltrativas evidentes.

Impresión:
Focos de condensación y atelectasia multifocales. Leve a moderado derrame pleural bilateral. Cardiomegalia. Dilatación del tronco de la arteria pulmonar, lo cual puede estar en contexto de hipertensión pulmonar.